Descripción de hallazgos:
Árbol traqueo-bronquial principal permeable. Opacidades en vidrio esmerilado predominantemente peribroncovasulares, que comprometen ampliamente el LSI y en menor medida el LSD y LM. Retículo subpleural difuso de mayor magnitud hacia las bases, homogéneo, asociado a algunas bronquiectasias por tracción en lóbulos inferiores. No se observa nódulos sospechosos. Superficies pleurales y pericardio sin alteraciones. Corazón de tamaño normal. Calcificaciones coronarias y del plano valvular aórtico. Grandes vasos mediastínicos de trayecto y calibre normales. Catéter venoso central derecho con extremo distal en vena cava superior. Ateromatosis cálcica aórtica y de troncos supraaórticos. No se observan linfonodos mediastínicos aumentados de tamaño. Hernia hiatal. Esqueleto torácico sin lesiones de aspecto agresivo. Cirrosis hepática. Moderada ascitis. Lesión exofítica renal derecha de 46 mm concordante con quiste en ecografía. Esplenomegalia.

Impresión:
Neumonía multifocal (patrón indeterminado para COVID-19). Enfermedad intersticial pulmonar difusa con elementos de fibrosis, con patrón indeterminado para UIP. Ateromatosis aortocoronaria y supraaórtica. Esclerosis cálcica valvular aórtica. Hernia hiatal. Cirrosis hepática asociada a moderada ascitis y esplenomegalia.